Hallazgos:
Examen técnicamente adecuado, con buena opacificación de la arteria pulmonar y sus ramas. Defecto de llene hipodenso y central en la rama para el lóbulo inferior derecho, con extensión a ramas segmentarias basales posterior-lateral y anterior, compatible con tromboembolismo El resto de los grandes vasos mediastínicos sin alteraciones. Tronco de la arteria pulmonar de 25 mm de diámetro. Cámaras cardiacas de tamaño conservado, con relación VD/VI < 1. No se observa derrame pericárdico. No se observa linfonodos mediastínicos aumentados de tamaño. Superficies pleurales sin alteraciones. Árbol traqueo-bronquial principal permeable. Pulmones adecuadamente insuflados, sin imágenes de condensación ni nódulos mayores a 4 mm. Atelectasias sunbsegmentarias en el lóbulo superior derecho y en el lóbulo inferior izquierdo. Esqueleto torácico sin lesiones traumáticas ni infiltrativas evidentes.

Impresión diagnóstica:
Tromboembolismo pulmonar segmentario ramas lóbulo inferior derecho.